TOMOGRAFÍA COMPUTADA DE TÓRAX

HALLAZGOS:
Árbol traqueobronquial permeable. Múltiples traqueoceles pequeños en pared posterolateral derecha de la tráquea, el de mayor tamaño de 5 mm. Bronquiectasias quísticas y varicosas en los lóbulos superiores, especialmente en los ápices, con mayor compromiso a izquierda, asociadas a retracción pleuroparenquimatosa, impactaciones mucosas y pequeños nódulos calcificados, así como en el segmento superior del lóbulo inferior izquierdo. Nódulos calcificados en segmento anterior del lóbulo superior derecho y língula, benignos. No se observa focos de condensación ni nódulos de carácter sospechoso. Corazón y grandes vasos de aspecto normal. Tronco de la arteria pulmonar mide 28 mm. Aorta abdominal con calcificaciones en su pared. Pericardio de aspecto normal. No se observa derrame pleural. Linfonodos mediastínicos, hiliares y axilares menores de 10 mm. Pared torácica sin lesiones traumáticas ni infiltrativas.

IMPRESIÓN:
Cambios de aspecto secuelar tuberculoso bilaterales. Ateromatosis aórtica.